Tomografía computada de tórax
Hallazgos: Examen técnicamente adecuado, con buena opacificación de la arteria pulmonar y sus ramas. No se observan defectos de llene en el árbol arterial pulmonar compatibles con trombos. Tronco de la arteria pulmonar de 29,5 mm de diámetro. Cámaras cardiacas de tamaño conservado, con relación VD/VI < 1. Grandes vasos mediastínicos de calibre conservado. Ateromatosis calcificada aorto-coronaria y de vasos supraaórticos. No se observan linfonodos mediastínicos aumentados de tamaño. No se identifica derrame pleural ni pericárdico. Vía aérea principal permeable. Tubo traqueal con extremo distal a 40 mm de la carina. Ascenso del hemidiafragma derecho. Ha disminuido la atelectasia parcial del lóbulo inferior, observándose actualmente opacidades en vidrio esmerilado que impresionan en contexto hipoventilatorio. Atelectasias subsegmentarias bibasales. Persiste la condensación de aspecto nodular en el lóbulo superior derecho, de menor tamaño que en estudio previo, actualmente mide 10 mm (imagen 76). La masa mediastínica ha disminuido de tamaño, mide aproximadamente 5 cm en el eje axial. Sonda enteral avanzada abdomen. Estructura ósea sin lesiones destructivas o infiltrativas. Han desaparecido las adenopatías de la región cervical inferior derecha, visibles en estudio previo. Engrosamiento de las glándulas suprarrenales, sin cambios.
Impresión diagnóstica: Examen sin evidencia de tromboembolismo pulmonar. Leve mayor expansión de la base pulmonar derecha, con atelectasias subsegmentarias bibasales. Condensación nodular derecha y tumor mediastínico anterior, de menor tamaño con respecto a estudio previo. Ateromatosis calcificada aortocoronaria y de vasos supraaórticos.